TC DE TÓRAX

DESCRIPCIÓN DE HALLAZGOS:
Árbol tráqueo-bronquial principal permeable. Grandes vasos mediastínicos de trayecto y calibre normal. Ateromatosis cálcica aortica. Corazón de tamaño normal. Nódulo solido en el segmento posterior del lóbulo superior derecho, de bordes espiculados, de 14 x 19 mm, asociado a bronquiectasias por tracción y retracción de cisura mayor adyacente. En el segmento anterior del lóbulo superior derecho se observa una zona con compromiso de aspecto intersticial, caracterizado por septos intelobulillares engrosados y micromódulos. En lóbulo inferior derecho, se observa nódulo pulmonar sólido de 4 mm en segmento basal anterior y nódulo calcificado de 2 mm en segmento basal lateral. En segmento basal posterior del lóbulo inferior izquierdo existe nódulo calcificado de 3 mm, y uno de aspecto sólido en segmento ápicoposterior del lóbulo superior izquierdo de 2 mm. No se observa derrame pleural. No se observa linfonodos mediastínicos aumentados de tamaño. Incidentalmente se observan lesiones hepáticas de aspecto quístico y una en segmento II hipodensa, de aspecto inespecífico.

IMPRESIÓN:
Lesión pulmonar en segmento posterior del lóbulo superior derecho sospechoso de lesión neoplásica. Pequeños nódulos pulmonares sólidos de naturaleza indeterminada. Aumento de grosor del intersticio en el segmento anterior del lóbulo superior derecho ¿linfangitis carcinomatosa? Lesión hepática hipodensa de naturaleza indeterminada.